Informe de TC de tórax
Hallazgos: Árbol tráqueo-bronquial principal permeable. Engrosamiento de la pared bronquial, difuso. Enfisema pulmonar moderado a severo, homogéneo, de predominio centrolobulillar. Grandes vasos mediastínicos de trayecto y calibre normal. Ateromatosis cálcica de arco aórtico. Sin imágenes de condensación. Nódulos sólidos de 3mm en segmento apical lóbulo superior derecho (imagen 49 y 50), 3 y 5mm segmento lateral lóbulo medio (imagen 197 y 220), 3mm segmento inferior língula (imagen 227) y subpleural de 5mm segmento superior lóbulo inferior derecho (imagen 175). No se observa derrame pleural. No se observa linfonodos mediastínicos aumentados de tamaño. Corazón de tamaño normal.
Impresión diagnóstica: Extenso enfisema centrolobulillar y paraseptal. Engrosamiento parietal bronquial compatible con compromiso de la vía aérea. Nódulos pulmonares de naturaleza indeterminada.